TC de tórax
Antecedentes clínicos: Aneurisma de aorta abdominal. Enfermedad arterial oclusiva.
Hallazgos: Aorta torácica de trayecto y calibre conservado. Placas de ateroma en el cayado y aorta descendente. Trombo parietal en la aorta descendente distal que disminuye hasta 30% el calibre vascular a este nivel. La aorta ascendente mide 38 mm y la descendente 30 mm. Troncos supraaórticos con placas de ateroma proximales, permeables y de calibre normal. Arteria pulmonar de calibre conservado. Aterosclerosis de arterias coronarias. Corazón con artefactos de movimiento, impresiona de tamaño normal. No se observan adenopatías mediastínicas o hiliares. Tráquea y bronquios permeables. Leve engrosamiento bronquial bilateral mayor en los lóbulos inferiores. No se observan focos de condensación o nódulos mayores de 5 mm. Reticulado subpleural basal bilateral. Estructura ósea sin lesiones destructivas o infiltrativas.
Impresión diagnóstica: Aterosclerosis aórtica. Trombo parietal en la aorta descendente distal con obstrucción menor de 50% del lumen a este nivel.